Informe de TC de tórax
Antecedentes: No disponibles en orden médica. No se cuenta con exámenes previos.
Descripción de hallazgos: Vía aérea principal permeable. No se observa focos de condensación ni nódulos pulmonares sospechosos. Pequeña opacidad nodular subpleural de 4 mm en el segmento apical del lóbulo superior derecho (imagen 22), inespecífica. Pequeño nódulo poligonal paracisural derecho, posiblemente corresponda a linfonodo intrapulmonar. No se observa derrame pleural. Grandes vasos mediastínicos permeables y de calibre conservado. Corazón de tamaño normal. Linfonodos mediastínicos de tamaño normal. Esqueleto torácico sin lesiones infiltrativas. Pequeña imagen hipodensa de 4 mm en el segmento hepático VI, puede corresponder a quiste.
Impresión: Sin hallazgos significativos.